Descripción de hallazgos: Tráquea y bronquios permeables, de calibre conservado. Parénquima pulmonar de estructura normal, sin focos de condensación ni nódulos. Superficies pleurales normales. Grandes vasos de trayecto y calibre conservado. Corazón de tamaño normal. No se observan adenopatías en las regiones cervicales inferiores, axilares, mediastínicas o hiliares. No se identifican lesiones óseas en el tórax.
Impresión: Examen sin hallazgos sugerentes de diseminación o recidiva de su enfermedad de base en el tórax.